Tomografía computada de tórax

Descripción de hallazgos:
Árbol tráqueo-bronquial principal permeable. Grandes vasos mediastínicos de trayecto y calibre normal. Pulmones bien insuflados, sin sombras de condensación Nódulo en relación a la cisura menor derecha de 5 mm y otro de 6 mm en el segmento apico-posterior izquierdo. No se observa derrame pleural. No se observa linfonodos mediastínicos aumentados de tamaño. Corazón de tamaño normal.

Impresión:
Pequeños nódulos pulmonares de naturaleza indeterminada.